Informe de TC de tórax

Descripción de hallazgos:
Árbol traqueobronquial principal permeable. Han aparecido algunas opacidades nodulares centrolobulillares pequeñas centrales bilaterales en el lóbulo superior derecho, en el segmento apicoposterior del lóbulo superior izquierdo y en el lóbulo inferior izquierdo, asociado a engrosamiento difuso de la vía aérea periférica. Foco de condensación - atelectasia en el segmento anterior del lóbulo superior derecho. Bandas atelectásicas en segmento basal posterior del lóbulo inferior derecho y en la língula. Persiste derrame pleural derecho, con densidad líquida, de moderada cuantía, sin cambios significativos respecto al estudio previo, no han aparecido signos de loculación. Corazón de tamaño aumentado. Leve derrame pericárdico, sin cambios. Pequeña calcificación septal. Aorta de calibre conservado. Ateromatosis cálcica de vasos supraaórticos, aorta y de arterias coronarias. El tronco arterial pulmonar mide de 33 mm. Catéter central derecho de inserción periférica con extremo distal en vena cava superior. No han aparecido linfonodos mediastínicos mayores a 10 mm. Fracturas costales antiguas anteriores bilaterales, sin cambios. Ha disminuido la ascitis, actualmente es mínima.

Impresión:
Ha aparecido foco de condensación - atelectasia en lóbulo superior derecho y pequeños nódulos centrolobulillares bilaterales, posiblemente de origen inflamatorio. Persiste moderado derrame pleural derecho, de similar cuantía. Signos de hipertensión pulmonar. Disminución de la ascitis. El resto del estudio sin cambios significativos que consignar.